TC de tórax
Descripción de hallazgos: Endoprotesis que cubre el arco y aorta descendente proximal, con elementos indemnes. Aneurisma excluido completamente trombosado, presenta un leve crecimiento a 8 cm vs 7,7 cm en ex. Previo, no presenta flujo en su interior, inclusive en fases tardías. Arteria innominada permeable, carótida y subclavia izquierdas ocluidas en su origen (hay flujo colateral que contrasta el lumen distal de a. subclavia y vertebral izquierdas). No hay evidencia de hematoma ni disección aorticas. Persiste leve estenosis con acodadura de la aorta descendente distal, así como placas ateromatosas. Corazón levemente aumentado de tamaño. Las imágenes de abdomen superior muestran signos de displasia fibromuscular de arteria renal izquierda, sin estenosis significativa. No hay derrame pleural ni pericardico. Arterias coronarias con finas calcificaciones, sin estenosis proximales. Resto sin cambios significativos.
Impresión diagnóstica: Leve aumento de tamaño de aneurisma excluido, sin evidencias de flujo en su interior. Ateromatosis de aorta torácica, displasia fibromuscular de arteria renal.